TC de tórax

Hallazgos:
Examen limitado por artefacto de movimiento respiratorio e hipoinsuflación. Tráquea y bronquios lobares permeables. Engrosamiento bronquial difuso bilateral con secreciones bronquiales distales y una imagen de aspecto nodular de 4 mm en relación al bronquio intermediario ¿secreción versus origen parietal?. Bronquiectasias cilíndricas en el LSI. No se observa focos de condensación. Opacidades parenquimatosas parcheadas en vidrio esmerilado bilaterales de predominio en lóbulos superiores asociado a engrosamiento septal liso. Pequeño imagen quística de 7 mm pulmonar a derecha. Engrosamiento nodular de la cisura menor. Leve derrame pleural izquierdo con atelectasias subsegmentarias del lóbulo inferior ipsilateral. No se aprecia derrame pleural derecho significativo. Engrosamiento nodular del hemidiafragma derecho en su aspecto posterior, con densidad de partes blandas, de aproximadamente 57 mm de extensión y 13 mm de espesor, parcialmente caracterizable en este estudio no contrastado. Pericardio sin alteraciones. Corazón aumentado de tamaño. Calcificaciones en el plano valvular aórtico y mitral. Grandes vasos mediastínicos de calibre y trayecto normales. El tronco de la arteria pulmonar mide 29 mm de calibre. Placas calcificadas en aorta y vasos supraaórticos. No se identifican linfonodos mediastínicos ni hiliares aumentadas de tamaño. Acuñamiento anterior del cuerpo de las vértebras D6 y D8. No se aprecian lesiones óseas de aspecto infiltrativo evidente. Dilatación de la vía biliar de hasta 10 mm en su porción pancreática. Imagen nodular con densidad líquida de 13 mm en el riñón derecho, posiblemente quística. Nódulo hiperdenso mamario izquierdo de 10 mm.

Impresión:
Las opacidades en vidrio esmerilado y engrosamiento intersticial de predominio en lóbulos superiores pueden estar en contexto de patología inflamatoria - Infecciosa, parece menos probable etiología congestiva. Engrosamiento nodular diafragmático derecho y de la cisura menor de naturaleza indeterminada y parcialmente caracterizables en este estudio no contrastado. Imagen nodular en bronquio intermediario, posiblemente secreción, aunque se sugiere controlar. Leve derrame pleural izquierdo. Ateromatosis aórtica y de vasos supraaórticos Fracturas por acuñamiento anterior de vértebras dorsales. Dilatación de la vía biliar de causa no evidente.